Informe de TC de tórax

Hallazgos:
Se obtuvo adecuado contraste de la arteria pulmonar y sus ramas. No se observan defectos de llene sugerentes de tromboembolismo pulmonar. Relación ventrículo derecho-ventrículo izquierdo es menor a uno. Tráquea y bronquios principales permeables, de calibre y trayecto conservado. Bronquiectasias del segmento posterior del lobulo superior derecho, asociados a areas de hipoatenuación y menor calibre de estructuras vasculares compatible con bronquiolitis constrictiva. Grandes vasos mediastínicos de calibre y trayecto normales. Aorta ascendente mide 34 mm, la aorta descendente mide 25 mm. El tronco de la arteria pulmonar mide 22 mm. Corazón de tamaño normal. No se observa derrame pericárdico. No se observa linfonodos mediastínicos aumentados de tamaño. No se observan focos de condensación. No se observa derrame pleural ni neumotórax. En el segmento posterior y apical del lóbulo superior derecho se observa un nódulo de 5 mm, calcificado. En los cortes altos del abdomen se observan clips quirúrgicos de colecistectomía.

Impresión:
Examen sin evidencias de tromboembolismo pulmonar actual. Nódulo pulmonar derecho, de aspecto benigno.